HALLAZGOS: Adecuada opacificación del tronco de la arteria pulmonar y sus ramas. Defecto de llenado parcial de la arteria lobar superior derecha, que se extiende a las ramas para los segmentos apical y anterior, y de la rama del segmento ápicoposterior izquierdo. No se observan otros defectos de llenado sugerentes de trombos. El tronco de la arteria pulmonar mide 24 mm de diámetro. El calibre de las arterias bronquiales se encuentra dentro del rango normal. La relación entre el diámetro del ventrículo derecho y el ventrículo izquierdo es menor a 1. Adenopatías mediastínicas, e hiliares bilaterales, mayores a izquierda, de hasta 22 mm. No se observa derrame pericárdico ni derrame pleural. Enfisema paraseptal y centrolobulillar de predominio periférico y en lóbulos superiores, que afecta en menor medida a los lóbulos inferiores. En ambos ápices se observa opacidad parenquimatosa subsegmentaria con elementos de fibrosis. Extensa opacidad parenquimatosa del lóbulo inferior izquierdo, con broncograma aéreo e imágenes aéreas. Incidentalmente se observan lesiones focales hepáticas de aspecto quístico de 14 mm en el segmento II, dos de 7mm y una de 11 mm en el segmento IV.
IMPRESIÓN: TEP segmentario apical y anterior del lóbulo superior derecho, apico posterior izquierdo, sin signos de hipertensión pulmonar. Enfisema pulmonar. Extensa condensación del lóbulo inferior izquierdo, de probable origen infeccioso sobre parénquima enfisematoso Adenopatías hiliares bilaterales y mediastínicas, y focos de condensación con elementos de fibrosis en ambos ápices, probablemente secuelas de TBC.